Informe de TC de tórax

Hallazgos:
Válvula aórtica: bicúspide con un rafe severamente calcificado entre los velos coronarios, con engrosamiento y gruesas calcificación de los velos. Medición del anillo valvular aórtico: Diámetro: 29 x 21.5 mm Área: 494 mm² Perímetro: 84 mm Distancia anillo -coronaria derecha: 14 mm Distancia anillo -coronaria izquierda: 14 mm Senos: 30 x 32 x 35mm Unión sino tubular: 33 x 33 mm. Aorta ascendente (a 4 cm del anillo): 37 mm Arco aórtico: Leve calcificación . Aorta descendente torácica diámetro: 21,7 mm Aorta abdominal diámetro mínimo: 13,3 mm Aneurisma de aorta abdominal: Ausente Ángulo mejor proyección de trabajo: RAO 20°, CAU 9° Accesos iliofemorales: Diámetro mínimo a derecha: 5,7 mm en segmento iliaco externo. Diámetro mínimo a izquierda: 6,7 mm en segmento iliaco externo. Tortuosidad a derecha: Moderada. Tortuosidad a izquierda: Severa. Calcificación a derecha: Mínima. Calcificación a izquierda: Mínima. Arteromatosis coronaria. Otros hallazgos: Pequeña hernia hiatal. Hígado disminuido de tamaño, de contornos nodulares y cisuras amplias, compatible con cirrosis hepática. Lesiones renales hipodensas bilaterales, la de mayor tamaño de 7 mm en el polo inferior izquierdo. Próstata aumentada de tamaño, mide hasta 55 mm en su eje transverso. Divertículos de colon, sin signos de complicación. Hernia inguinal derecha con contenido adiposo y parte de la vejiga en su interior. Hernia inguinal izquierda con contenido adiposo, sin signos de complicacion.

Impresión diagnóstica:
Accesos vasculares iliofemorales de amplitud suficiente a izquierda, limite a derecha. Ateromatosis coronaria.